Hallazgos: Árbol tráqueo-bronquial principal permeable. Pulmones bien insuflados, sin imágenes de condensación. Persisten múltiples nódulos pulmonares bilaterales, los mayores de 8 mm en la língula, de 7 mm en el segmento basal posterior del LID y de 7 mm en el segmento basal anterior del LID, estables respecto a control previo. Superficies pleurales y pericardio sin alteraciones. Corazón de tamaño normal. Grandes vasos mediastínicos de trayecto y calibre normales. Ateromatosis cálcica aórtica y de arterias coronarias. No se observan linfonodos mediastínicos aumentados de tamaño. Pequeñas hernias diafragmaticas posteriores con contenido adiposo, sin cambios respecto a examen previo. Esqueleto torácico sin alteraciones significativas.
Impresión diagnóstica: Múltiples nódulos pulmonares estables respecto a examen previo de hace dos años, de aspecto benigno. Ateromatosis cálcica aortica y de arterias coronarias.